Tomografía computada de tórax
Hallazgos: Árbol traqueo-bronquial principal permeable. Pulmones adecuadamente insuflados, sin imágenes de condensación. Opacidad nodular de 4 mm en segmento apical de LSD de aspecto benigno. Superficies pleurales sin alteraciones. Corazón de tamaño normal. Pericardio sin alteraciones. Calcificaciones parietales aorticas. Gruesas calcificaciones de la válvula aórtica. Grandes vasos mediastínicos de trayecto y calibre normales. No se observan linfonodos mediastínicos aumentados de tamaño. Esqueleto torácico sin lesiones.
Impresión: Sin hallazgos sugerentes de diseminación secundaria en el tórax. Valvulopatía aórtica.